Informe de TC de tórax

Hallazgos:
Árbol traqueo-bronquial principal permeable. Nódulo sólido en el segmento basal posterior del lóbulo inferior derecho de 13 mm (imagen 206). Nódulo sólido subpleural en el segmento posterior del lóbulo superior derecho, de 10 mm (imagen 125). Dos nódulos de 5 mm en los segmentos basal posterior del lóbulo inferior derecho y basal lateral del lóbulo inferior izquierdo (imágenes 168 y 202). Otras pequeñas imágenes nodulares mayores de 5 mm subpleural bilaterales. Nódulo subpleural calcificado en el segmento apicoposterior del lóbulo superior izquierdo de 3 mm, benigno (imagen 57). Bandas atelectásicas bibasales de predominio derecho. No se observa derrame pleural. Corazón de tamaño normal. Grandes vasos mediastínicos de calibre y trayecto normales. Mínima ateromatosis cálcica aórtica. Linfonodo de 7 mm en ligamento pulmonar izquierdo, inespecífico. No se observa linfonodos mayores de 10 mm. Esqueleto torácico sin lesiones. Nódulo con densidad tejido adiposo de 36 mm en el plano axial intramuscular en el hombro derecho.

Impresión:
Nódulos pulmonares bilaterales de naturaleza indeterminada. Lesión de estirpe lipomatosa intramuscular en el hombro derecho.